TOMOGRAFÍA COMPUTADA DE TÓRAX

HALLAZGOS:
Arbol traqueo-bronquial principal permeable. Parénquima pulmonar sin imágenes de condensación. Nódulo calcificado en el segmento basal posterior del lóbulo inferior izquierdo que mide 4 mm. No se observan linfonodos mediastínicos aumentados de tamaño. Corazón de tamaño normal. Grandes vasos mediastínicos de trayecto y calibre normales. Calcificaciones parietales en cayado aórtico. Superficies pleurales y pericárdicas sin alteraciones. Esqueleto torácico sin lesiones destructivas. Lesion focal hipervascular en el segmento VI del lóbulo hepatico derecho de naturaleza indeterminada.

IMPRESIÓN:
Lesión focal en el segmento VI hepático, indeterminada, se sugiere estudiar dirigidamente con TC de abdomen trifásico.